HALLAZGOS:
Tráquea y bronquios principales permeables. Traqueocele en cara anterior de 3 mm. Engrosamiento bronquial bilateral mayor en las regiones basales Cambios cicatriciales en ambos ápices pulmonares, mayor en izquierda. Enfisema pulmonar de predominio centrolobulillar, moderado, mayor en los lóbulos superiores. En segmento superior del lóbulo inferior derecho se observa nódulo sólido, espiculado de 13 mm de diámetro. Nódulo en vidrio esmerilado de 7 mm, ubicado en segmento anterior del lóbulo superior izquierdo (imagen 43). Múltiples nódulos pulmonares bilaterales, menores de 5 mm. Engrosamiento de los septos interlobulillares en el LM, língula y en menor magnitud en LSD. Derrame pleural bilateral de moderada cuantía, sin signos de tabicación o engrosamiento pleural. Derrame pericárdico de leve cuantía. Atelectasia pasiva de gran parte de ambos lóbulos inferiores asociado al derrame. Grandes vasos del mediastino de trayecto y calibre normal. Corazón de tamaño normal Linfonodos de hasta 16 mm en zona subaórtica, paratraqueal derecha e izquierda, hiliar derecha, en ambos hilios pulmonares, prevascular y paraesofágica derecho. Esqueleto torácico sin lesiones infiltrativas ni traumáticas evidentes. Linfonodos cervicales inferiores levemente aumentados de tamaño.

IMPRESIÓN:
Derrame pleural bilateral de moderada cuantía y leve derrame pericárdico. Atelectasia en ambos lóbulos inferiores asociado al derrame. Adenopatías mediastínicas e hiliares bilaterales. ¿Obs. Enfermedad linfoproliferativa? El engrosamiento septal puede estar en contexto de un edema por reabsorción del derrame o infiltración linfática. Enfisema pulmonar. Nódulo en lóbulo inferior derecho de naturaleza indeterminada. Podría corresponder a una lesión neoplásica o eventualmente inflamatoria.